Informe de TC de tórax

Hallazgos:
Vía principal permeable. No se observa imágenes de condensación ni nódulos sospechosos. Escaso retículo subpleural en el segmento lateral del LM y basal derecho, asociado a aisladas bronquiolectasias por tracción, sin cambios. Superficies pleurales y pericardio sin alteraciones. Corazón de tamaño normal. Grandes vasos mediastínicos permeables, de calibre normal. Ateromatosis aórtica. No se observa linfonodos mediastínicos mayores de 10 mm. No se identifica lesiones óseas traumáticas ni destructivas.

Impresión diagnóstica:
Examen sin evidencia de diseminación torácica. Ateromatosis aórtica.